Informe de TC de tórax
Hallazgos: Tráquea y grandes bronquios permeables. Alteración de la arquitectura pulmonar caracterizada por relleno alveolar retractil peribroncovascular y periféricos, con tendencia a conformar un patrón perilobulillar, que se distribuyen en forma simétrica ambos campos, predominando en lóbulos inferiores, se asocia a leves bronquiectasias por tracción. No hay panal. En las imágenes en espiración se observan focos de atrapamiento aéreo. Corazón y grandes vasos del mediastino de calibre y trayecto normal, sin adenopatías mediastínicas. Tronco de arteria pulmonar de calibre normal. Tiroides aumentada de tamaño, con nódulos. Superficies pleurales, pericardio sin alteraciones significativas.
Impresión diagnóstica: Enfermedad pulmonar difusa con patrón no consistente con UIP, sugerente de neumonía organizada. Bocio nodular.